Hallazgos: Tráquea permeable, de calibre normal. Leve engrosamiento de las paredes bronquiales. Algunas impactaciones mucosas de la vía aérea distal. Pulmones adecuadamente insuflados, sin imágenes de condensación. No se observa nódulos pulmonares sospechosos. Superficies pleurales y pericardio sin alteraciones. Corazón de tamaño normal. Grandes vasos mediastínicos de trayecto y calibre normales. Placas cálcicas aórticas y coronarias. No se observa linfonodos mediastínicos aumentados de tamaño. Esqueleto torácico sin lesiones traumáticas ni infiltrativas evidentes. Espondilosis dorsal.
Impresión: Ateromatosis aórtica y coronaria.